Hallazgos:
Tráquea y bronquios principales permeables. Pulmones adecuadamente insuflados, sin imágenes de condensación. Se observan bronquiectasias bilaterales, de predominio en ambos lóbulos inferiores, algunas con tapones mucosos. Además se observan nódulos centrolobulillares en árbol en brote, más destacado lóbulo superior y lóbulo medio. Patrón de atenuación en mosaico la regiones basales que sugiere obstrucción de la vía aérea distal. No se observan nódulos mayores a 4mm. Atelectasia subsegmentarias en la língula. Superficies pleurales y pericardio sin alteraciones. Corazón de tamaño normal. Grandes vasos mediastínicos de trayecto y calibre normales. No se observan linfonodos mediastínicos aumentados de tamaño. Esqueleto torácico sin lesiones traumáticas ni infiltrativas evidentes.

Impresión diagnóstica:
Bronquiectasias bilaterales. Signos de bronquiolitis infecciosa. Signos sugerentes obstrucción de la vía aérea distal.